Informe de TC de tórax
Hallazgos: Engrosamiento pleural derecho y disminución de volumen pulmonar. Persiste en el lóbulo medio imagen de atelectasia redonda que no ha cambiado de morfología ni tamaño. También se observa una imagen de atelectasia redonda en el segmento superior del lóbulo inferior derecho, también sin variación. Moderado enfisema centrolobulillar. Marcapaso pectoral izquierdo con electrodos en aurícula, ventrículo y vena cardíaca mayor. La aorta ascendente mide 44 mm y la descendente 30 mm. El tronco de la arteria pulmonar principal mide 28 mm. Pericardio sin alteraciones.
Impresión: Engrosamiento pleural derecho. Atelectasias redondas sin cambios al comparar con estudio anterior. Enfisema centrolobulillar. Dilatación de aorta ascendente.